Hallazgos: Árbol traqueo-bronquial principal permeable. Mayor extensión de las opacidades en vidrio esmerilado visibles en el examen previo, actualmente afectando todos lóbulos pulmonares, con mayor extensión y compromiso de ambas bases pulmonares, algunas de ellas con engrosamiento septal con apariencia de empedrado. No se observan nódulos sospechosos. No se observa derrame pleural. Corazón de tamaño normal. Superficie pericárdica sin alteraciones. Grandes vasos mediastínicos de calibre conservado. No se observan linfonodos mediastínicos ni axilares mayores de 10 mm. Reservorio de quimioterapia en región pectoral derecha con extremo distal del catéter en vena cava superior. Lesiones escleróticas de aspecto no agresivo en el cuarto y noveno arcos costales izquierdos, sin cambios. En el esqueleto torácico no se observan lesiones de aspecto agresivo.
Impresión: Neumonía multifocal con mayor extensión de las opacidades en vidrio esmerilado, hallazgos altamente sugerentes de neumonía por COVID 19. Resto sin cambios.